TC de tórax
Descripción de hallazgos: Vía aérea principal permeable. No se observan focos de condensación. Nódulos de 4 mm en el segmento basal lateral del lóbulo inferior derecho (imagen 195, 238). Nódulo de 4 mm en el segmento basal posterior del LID (imagen 206). Nódulo de 3 mm en el segmento ápico-posterior del LSI (imagen 93). Nódulo de 3 mm en segmento basal lateral del lóbulo inferior izquierdo (imagen 249). Bandas atelectásicas en ambos lóbulos inferiores. Superficies pleurales y pericardio sin alteraciones. Corazón de tamaño normal. Grandes vasos mediastínicos de calibre y trayecto normales. No se observan linfonodos mediastínicos aumentadas de tamaño. Esqueleto torácico sin lesiones traumáticas ni infiltrativas evidentes. Cambios degenerativos en la columna dorsal.
Impresión: Pequeños nódulos pulmonares bilaterales, de naturaleza indeterminada.